Descripción de hallazgos:
Examen técnicamente adecuado, con buena opacificación de la arteria pulmonar y sus ramas. No se observan defectos de llene en el árbol arterial pulmonar compatibles con trombos ni signos de sobrecarga ventricular derecha. Cámaras cardiacas de tamaño conservado, con relación VD/VI < 1. Tronco de la arteria pulmonar de 22 mm de diámetro. Grandes vasos mediastínicos sin alteraciones. Adenopatía paratraqueal inferior derecha, múltiples linfonodos mediastínicos prominentes. No se observa derrame pleural ni pericárdico. Árbol traqueo-bronquial principal permeable. Pulmones adecuadamente insuflados, sin imágenes de condensación ni nódulos pulmonares mayores de 5 mm de diámetro. Tenues opacidades de esmerilado en los segmentos basales de ambos lóbulos inferiores, inespecífica. Atelectasia lineal en el segmento lingular superior. Esqueleto torácico con cambios degenerativos, no se identifican lesiones óseas traumáticas ni destructivas.

Impresión:
Examen sin evidencias de tromboembolismo pulmonar. Adenopatía paratraqueal inferior derecha y linfonodos mediastínicos prominentes.